TC de tórax
Hallazgos: Tráquea y bronquios principales de calibre normal, permeables. No se observan imágenes de condensación. La masa pulmonar en segmento apicoposterior del lóbulo superior derecho descrita en estudio previo, que en su conjunto mide hasta 35 mm, no muestra cambios significativos de tamaño. Nódulos pulmonares sólidos derechos, los de mayor tamaño de 10 y 15 mm en segmentos posterior del lóbulo superior y superior del lóbulo inferior respectivamente, tampoco muestran cambios significativos tamaño. No han aparecido nuevos nódulos pulmonares mayores de 5 mm. Conglomerado de adenopatías hiliares izquierdas que mide aproximadamente 35 x 31 x 35 mm en sus diámetros axiales principales y cefalocaudal respectivamente, sin cambios significativos. No se han agregado nuevas adenopatías en mediastino ni axilares. Pericardio sin alteraciones. No se observa derrame pleural. Grandes vasos mediastínicos de calibre y trayecto normales. Corazón de tamaño normal. Esqueleto torácico sin lesiones de aspecto infiltrativo evidentes. Discreto hundimiento de la plataforma superior del cuerpo vertebral de T5, sin cambios.
Impresión: Masa pulmonar izquierda y nódulos derechos estables. No se han agregado nuevos nódulos pulmonares. Conglomerado de adenopatías en hilio pulmonar izquierdo, sin variación significativa de tamaño.